Informe de TC de tórax

Hallazgos:
Árbol tráqueo-bronquial principal permeable. La aorta ascendente mide 35 mm y la descendente 28 mm. El tronco de la arteria pulmonar mide 35 mm. Bandas atelectásicas subsegmentarias basales subpleurales bilaterales. Nódulos pulmonares: Localización Tipo Tamaño (mm) Segmento anterior del LSD Sólido 3mm Segmento basal lateral LID (subpleural) Sólido 6mm Segmento apicoposterior del LSI Sólido 4mm No se observa derrame pleural. No se observa linfonodos mediastínicos aumentados de tamaño. Corazón aumentado de tamaño. Calcificaciones en el anillo de la válvula mitral. Incidentalmente se observa nódulo tiroideo izquierdo de 11 mm.

Impresión:
Pequeños nódulos pulmonares de naturaleza indeterminada. Cardiomegalia. Aumento de calibre de la arteria pulmonar. Ateromatosis cálcica aórtica y de la valva mitral Nódulo tiroideo izquierdo.